TC DE TÓRAX

DESCRIPCIÓN DE HALLAZGOS:
Vía aérea principal permeable. Ascenso del hemidiafragma derecho. Pulmones sin focos de condensación. Nódulo pulmonar calcificado de 3 mm en el segmento ápico-posterior del lóbulo superior izquierdo (imagen 53), benigno. No se observa otros nódulos. Superficies pleurales y pericárdica sin alteraciones. Aurícula izquierda de hasta 28 mm2 de área. Resto de las cavidades cardíacas impresionan de tamaño normal. Grandes vasos mediastínicos de calibre y trayecto conservado. No se observa linfonodos mediastínicos aumentados de tamaño. No se observa lesiones óseas traumáticas ni destructivas evidentes. Adyacente al lóbulo tiroideo derecho se observa un nódulo sólido de 17 mm. Prótesis mamaria derecha. Calcificaciones gruesas en el tejido mamario a derecha.

IMPRESIÓN DIAGNÓSTICA:
Nódulo sólido cervical inferior derecho, que puede ser de origen tiroideo o corresponder a adenopatía. Se sugiere complementar estudio con ultrasonido para mejor caracterización. Leve aumento de tamaño de la aurícula izquierda.